Tomografía computada de tórax
Hallazgos: Arbol traqueobronquial permeable. Insuflación pulmonar adecuada. Escasas imágenes de atrapamiento aéreo lobulillar en ambos lóbulos inferiores, mayor a izquierda. Tenues densidades centrolobulillares en los lóbulos superiores. En mediastino se observa linfondos aumentados de tamaño en la ventana aortopulmonar y a nivel del cayado de la ácigos. También se observa algunos linfonodos aumentados de tamaño en ambos hilios pulmonares, más a derecha. Cámaras cardíacas de tamaño normal. No se observa derrame pericárdico. No se observa derrame pleural.
Impresión: Las densidades centrolobulillares descritas pueden corresponder a manifestación de bronquiolitis respiratoria del fumador.